ANTECEDENTES CLÍNICOS: Tumor maligno de la vejiga, etapificación.
HALLAZGOS: Vía aérea principal permeable, de paredes pasadas. No se observa focos de condensación. Banda atelectásica en el lóbulo inferior izquierdo. Leve enfisema pulmonar centroacinar. Nódulo pulmonar sólido de 5 mm en la língula (imagen 189). Otro pequeño nódulo periférico de 5 mm en el segmento posterior del lóbulo superior derecho (imagen 72) Tiroides aumentada de tamaño y de parénquima heterogéneo. Grandes vasos mediastínicos permeables y de calibre normal. Placas de ateroma parcialmente calcificadas parietales aórticas y en el origen de los troncos supraaórticos. Corazón de tamaño normal. No se observa derrame pericárdico. Hernia hiatal por deslizamiento, con fondo gástrico ascendido al tórax. No se observa adenopatías mediastínicas o hiliares. Superficie pleural lisa, sin derrame. Esqueleto torácico sin lesiones destructivas.
IMPRESIÓN: Pequeños nódulos pulmonares de naturaleza indeterminada. Enfisema pulmonar. Ateromatosis aórtica. Hernia hiatal. Bocio